Informe de TC de tórax

Descripción de hallazgos:
Árbol traqueo bronquial principal permeable. Pulmones adecuadamente insuflados. Tenue opacidad en vidrio esmerilado difusa. Bandas atelectásicas en ambas bases y en el segmento lingular del LSI. No se identifican nódulos mayores de 5 mm. Superficies pleurales sin alteraciones. Corazón de tamaño normal. Pericardio sin alteraciones. Grandes vasos mediastínicos sin alteraciones. Linfonodos mediastínicos de tamaño normal. Esqueleto torácico sin alteraciones.

Impresión diagnóstica:
Opacidad en vidrio esmerilado difusa, en el contexto plantea infección por germen oportunista. Bandas atelectásicas bibasales y en el segmento lingular del lóbulo superior izquierdo.